Antecedentes clínicos: Disnea en estudio.
Hallazgos: Tráquea y bronquios permeables, de calibre conservado.
Impresión diagnóstica: Bandas parenquimatosas basales que corresponden a atelectasias subsegmentarias o cicatriciales. No se identifican focos de condensación, signos de enfermedad intersticial o sospechoso de atrapamiento aéreo. Superficies pleurales normales. Corazón y grandes vasos desviados a izquierda Aorta torácica y arteria pulmonar de calibre conservado. Linfonodos hiliares y mediastínicos tamaño normal. Pectus excavatum con el índice de Haller de 5,6. No se observan lesiones óseas destructivas o infiltrativas. En la mama izquierda se observa contorno nodular que puede corresponder a una lesión quística. Impresión: Cambios quirúrgicos pulmonares derechos. Pectus excavatum con compresión del mediastino y desviación del corazón y estructuras vasculares a izquierda